Tomografía computada de tórax
Hallazgos: Árbol traqueo bronquial principal permeable. Pequeñas densidades nodulares centrolobulillares en el lóbulo superior derecho compatibles con impactación mucosa de la vía aérea pequeña. Pequeños nódulos pulmonares bilaterales menores de 5 mm, sin cambios. Grandes vasos mediastínicos de trayecto y calibre normales. Abundantes placas calcificadas en las paredes aórticas. Corazón levemente aumentado de tamaño sin cambios. Calcificaciones en territorio de arterias coronarias. Pequeños linfonodos derechos retrocrurales y para aórticos, sin cambios significativos. Dispositivo marcapasos con electrodos en aurícula derecha y ventrículo derecho. Reservorio de quimioterapia con su extremo distal del catéter en vena cava superior.
Impresión: Control de Ca de colon. Pequeños nódulos pulmonares bilaterales de naturaleza indeterminada, sin cambios.